TC de tórax

Descripción de hallazgos:
Árbol tráqueo bronquial principal permeable. No se observan imágenes de condensación ni nódulos. Superficie pleural y pericardio sin alteraciones. Corazón de tamaño normal. Reemplazo adiposo en la pared anteroseptal. Stent de arteria coronaria izquierda Grandes vasos mediastínicos de calibre y trayecto conservado. No se observan linfonodos aumentados de tamaño en el mediastino. Esqueleto torácico sin lesiones traumáticas ni destructivas.

Impresión:
Stent en arteria coronaria DA. Reemplazo adiposo en pared anteroseptal del VI, compatible con secuelas de infarto antiguo.